Tomografía computada de tórax
Hallazgos: Extenso enfisema de partes blandas cervicales, de pared torácica anterior, lateral, posterior y de hombros, con tubo de drenaje mal situado con extremo distal en espesor de la pared torácica anterior derecha. Vía aérea central permeable. Neumotórax derecho leve y laminar a izquierda. Neumomediastino. Opacidades de relleno alveolar y condensación peribronquial en segmento posterior del lóbulo superior derecho, en lóbulo medio y en lóbulo inferior. Superficie pleural derecha con extenso engrosamiento difuso, irregular, nodular, de hasta 32 mm de grosor, de realce heterogéneo, que contacta ampliamente mediastino, engloba la vena cava y reduce levemente el calibre de la arteria pulmonar para el segmento basal anterior del lóbulo inferior derecho. Leve derrame pericárdico. Corazón de tamaño normal. Grandes vasos mediastínicos de trayecto y calibre normales. Ateromatosis aortocoronaria. No se observan linfonodos mediastínicos aumentados de tamaño. Adenopatías del ligamento gastrohepatico de hasta 7 mm. Fractura del arco anterolateral de la sexta costilla derecha.
Impresión diagnóstica: Engrosamiento pleural derecho de aspecto neoplásico, compatible con diagnostico de referencia. Extenso enfisema de partes blandas según lo descrito con extremo distal de tubo de drenaje derecho mal situado. Neumomediastino. Neumotórax bilateral, leve a derecha, laminar a izquierda. Opacidades de relleno alveolar y condensación peribronquial derechas. Leve derrame pericárdico. Ateromatosis aortocoronaria. Fractura del arco anterolateral de la sexta costilla derecha. Adenopatías del ligamento gastrohepático de hasta 7 mm.